Informe de TC de tórax

Descripción de hallazgos:
Arbol traqueo bronquial principal de calibre normal y permeable. Nodulo calcificado de 4 mm. en el segmento basal anterior del lóbulo inferior derecho. Condensación en el segmento lateral del lóbulo medio, con discreto componente atelectasico. Opacidades focales en vidrio esmerilado en el segmento apical del lóbulo superior derecho, segmento medial del lóbulo medio, segmento lateral del lóbulo inferior derecho y en segmento apico posterior del lóbulo superior izquierdo. No hay derrame pleural ni hemotórax. Corazón de tamaño normal, con derrame pericárdico laminar. Grandes vasos en mediastino permeables y de calibre normal. No se observa adenopatías axilares, hiliares ni mediastínicas. Nódulo suprarrenal izquierdo de 7 mm., de naturaleza indeterminada.

Impresión:
Los hallazgos descritos son compatibles con neumonia multifocal. Nodulo SSRR izquierdo de naturaleza indeterminada.